Tomografía computada de tórax

Hallazgos:
Tráquea y bronquios principales permeables. No se observa imágenes de condensación ni nódulos pulmonares sospechosos. Fino retículo subpleural en zonas de declive, que puede estar en contexto de hipoinsuflación. Signos de atrapamiento aéreo en las imágenes en espiración. Superficies pleurales y pericardio sin alteraciones. Corazón de tamaño normal. Grandes vasos mediastínicos de calibre y trayecto conservados. Dilatación del tronco arteria pulmonar que mide hasta 35 mm de diámetro transverso. Ateromatosis calcificada aortocoronaria. No se identifican linfonodos mediastínicos mayores a 10 mm. Pequeños linfonodos paracardíacos de hasta 8 mm. No se observan lesiones óseas infiltrativas ni destructivas. En la pared anterior del tórax, por delante del cuerpo esternal se visualiza un nódulo parcialmente delimitado, de 20 mm de diámetro, con un área de mayor densidad adyacente y aumento de atenuación del tejido adiposo. Sin uso de contraste la lesión presenta una densidad de 67 UH. No se observan calcificaciones. Hígado de contorno nodular con aumento de tamaño del lóbulo caudado y del bazo, que puede ser secundario a un daño hepático crónico. Quiste hepático.

Impresión:
Nódulo subcutáneo anterior en la pared torácica de aspecto inflamatorio y con cambios inflamatorios del tejido adiposo adyacente. No hay evidencia de un compromiso de la superficie ósea o fractura esternal. Leve dilatación del tronco arteria pulmonar. Aterosclerosis aórtica y coronaria.